Tomografía computada de tórax

Descripción de hallazgos:
Árbol traqueo bronquial principal permeable. Nódulo de angular que contacta la pleura del lóbulo inferior izquierdo, de 5 mm paréntesis imagen 220). Nódulo poligonal de base pleural de 5 mm en la língula (imagen 175). Ambos nódulos tienen características de posibles linfonodos. Leve engrosamiento pleuropulmonar apical bilateral y algunas opacidades reticulares en segmentos posteriores que revierten al adquirir en prono. Superficie pericárdica sin alteraciones. Corazón de tamaño normal. Grandes vasos mediastínicos de calibre y trayecto normales. No se observa linfonodos mediastínicos aumentados de tamaño. Esqueleto torácico sin lesiones infiltrativas evidentes. Pequeña lesión esclerótica de 8 mm en el cuerpo vertebral de T4. Nódulo tiroideo hipodenso izquierdo.

Impresión:
Nódulos pulmonares con características de posible linfonodos. Nódulo tiroideo.